TOMOGRAFÍA COMPUTADA DE TÓRAX
DESCRIPCIÓN DE HALLAZGOS: Árbol traqueo bronquial principal permeable. Existen algunas secreciones en la tráquea que se movilizan con la tos. Signos de enfermedad insterticial caracterizados por retículo subpleural con gradiente apico-basal, asociado a bronquiectasias por tracción, sin panal. No se observan focos de condensación ni nódulos. Placas calcificadas pleurales basales derechas. También se observa engrosamiento pleural en el lado izquierdo, sin calcificaciones en la placa en la superficie diafragmática izquierda. No se observa derrame pleural. Pericardio sin alteraciones. Corazón de tamaño normal. Grandes vasos mediastínicos de calibre normales. Como variante anatómica, la arteria carótida izquierda nace del tronco braquiocefálico derecho. Ateromatosis aortica calcificada. Adenopatía paratraqueal inferior de hasta 11 mm con calcificaciones. También existen linfonodos hiliares y subcarinales con calcificaciones. Esqueleto torácico sin lesiones traumáticas ni infiltrativas evidentes.
IMPRESIÓN: Enfermedad instersticial pulmonar difusa, de patrón posible UIP. Dado la presencia de placas y calcificaciones pleurales y ganglios calcificados, considerar asbestosis dentro del diagnóstico diferenciale. Ateromatosis aortica calcificada.